Tomografía computada de tórax
Hallazgos: Tráquea y bronquios principales permeables. En el parénquima pulmonar no se observan nódulos ni signos de compromiso intersticial. Superficies pleurales sin alteración. En el mediastino los grandes vasos tienen calibre normal. Arteria subclavia derecha aberrante como variante. El diámetro de esta arteria subclavia es de 1.8 cm. en su origen. Ateromatosis aórtica. No se observan linfonodos hiliares o mediastínicos aumentados de tamaño.
Impresión: Examen sin evidencias de diseminación secundaria intratorácica. Arteria subclavia derecha aberrante como variante.